Tomografía computada de tórax
Descripción de hallazgos: Tráquea y bronquios principales permeables, con contenido escaso de líquido denso en tercio distal de tráquea y bronquios principales. Pulmones poco insuflados En el parénquima pulmonar, no se observan focos de condensacón. Múltiples imágenes nodulares bilaterales, de predominio peribroncovascular de hasta 16 milímetros, compatibles con implantes secundarios, de mayor tamaño. No se observa derrame pleural ni neumotórax. Corazón de tamaño conservado, no se observa derrame pericárdico. Aorta torácica de calibre conservado, con algunas placas calcificadas en su periferia. Múltiples adenopatías parahiliares, subcarinales y paratraqueal inferior derecha, bilaterales de predominio derecho. Masa renal derecha, de hasta 163 mm, de mayor tamaño respecto a exámenes previos . Colelitiasis con calculo calcificado in situ. Lesiones líticas en cabeza humeral y escápulas derechas, de mayor tamaño, mide hasta 25 mm (previo 13 mm)
Impresión: Lesiones pulmonares, óseas, y compromiso adenopático de mayor tamaño y número respecto a exámenes previos. Colelitiasis.